TC DE TÓRAX

HALLAZGOS:
Árbol tráqueo-bronquial principal permeable. Catéter venoso central bien posicionado, con lúmen distal en VCS. Grandes vasos mediastínicos de trayecto y calibre normal. Pulmones bien insuflados. Nódulo pulmonar calcificado de 3.0 mm en segmento anterior de LSD. Nódulo pulmonar de 2.6 mm en segmento posterior de LSD. Nodulo de 3.8 mm en segmento lingular superior. Nódulo pulmonar de 4 mm en segmento basal anteromedial de LII. No se observa derrame pleural. No se observa linfonodos mediastínicos aumentados de tamaño. Corazón de tamaño normal.

IMPRESIÓN DIAGNÓSTICA:
Nódulos pulmonares sin cambios significativos en comparación de examen previo.